Hallazgos: Tráquea y bronquios principales permeables. No se observan imágenes de condensación ni nódulos sospechosos. Superficie pleural y pericardio sin alteraciones. Grandes vasos mediastínicos de calibre y trayecto conservados. Corazón de tamaño normal. No se observan linfonodos mediastínicos ni axilares aumentado de tamaño.. Esqueleto torácico sin lesiones infiltrativas ni destructivas evidentes. Engrosamiento parietal de la unión gastroesofágico que se continúa hacia el estómago, determinando disminución del lumen y leve dilatación del esófago hacia proximal.
Impresión: Engrosamiento parietal en unión gastroesofágica de aspecto neoplásico. Se sugiere estudio dirigido.